TC de tórax
Descripción de hallazgos: Vía aérea principal permeable. Han disminuido significativamente los focos de condensación de los lóbulos inferiores y del lóbulo superior izquierdo, actualmente corresponden prácticamente sólo a vidrio esmerilado. Las condensaciones del lóbulo superior derecho y del segmento superior del lóbulo inferior derecho han disminuido también de tamaño, persiste una cavitación apical a derecha. Moderado derrame pleural bilateral, no loculado. Se ha retirado el drenaje multipropósito izquierdo. Corazón con dilatación de la aurícula izquierda, no se observa derrame pericárdico. Dilatación y defectos de llenado centrales en las ramas segmentarias de la arteria pulmonar para el lóbulo superior izquierdo, con extensión ramas subsegmentarias, compatibles con trombos, en este estudio no angiográfico. El tronco arterial pulmonar mide 26 mm. El resto del estudio no presenta cambios significativos.
Impresión: Tromboembolismo pulmonar de aspecto agudo segmentario izquierdo, sin signos de sobrecarga ventricular derecha. Moderado derrame pleural bilateral. Significativa disminución de las condensaciones bilaterales, según lo descrito.